Descripción de hallazgos: Artefacto de movimiento que limita el examen. Árbol traqueo-bronquial principal permeable. Pulmones adecuadamente insuflados, sin imágenes de condensación ni nódulos. Superficies pleurales y pericardio sin alteraciones. Corazón de tamaño normal. Grandes vasos mediastínicos de trayecto y calibre normales. Mùltiples placas parietales calcificadas aórticas. No se observan linfonodos mediastínicos aumentados de tamaño. Se identifica un ascenso de parte del fondo gástrico hacia la cavidad torácica configurando una hernia hiatal de aproximadamente 7 cm durante el estudio. Múltiples acuñamientos vertebrales por fracturas flexos compresivas no recientes.
Impresión: Hernia hiatal. Ateromatosis aórtica.